TC de tórax
Hallazgos: Árbol traqueo bronquial principal permeable. Se demuestra un compromiso pulmonar difuso caracterizado por extensas opacidades reticulares, que predominan en las bases, asociado a bronquiolectasias por tracción y algunas áreas periféricas de condensación, sin áreas de panalización. Hay enfisema de distribución preferentemente centro lobulillar y predominio de los lóbulos superiores, de carácter moderado. El plano cisural izquierda se observa una imagen bi convexa con los caracteres de un derrame intra cisural, de 5 x 3 cm aproximadamente. Derrame pleural bilateral de leve cuantía mayor a derecha. Hernia diafragmática izquierda póstero lateral, de contenido adiposo. Aorta torácica de calibre normal, con múltiples placas ateromatosas parietales al igual que las arterias coronarias. Marcapaso en pared torácica superior izquierdo con electrodo a nivel del ventrículo derecho. Corazón aumentado de tamaño, con predominio de las cavidades izquierdas. No observo derrame pericárdico.
Impresión: Enfisema pulmonar asociado a fibrosis. Derrame pleural bilateral, con componente intra cisural izquierdo. Los focos periféricos de condensación descritos en los lóbulos inferiores pudieran estar en contexto de un cuadro infeccioso agudo asociado. Cardiomegalia. Ateromatosis aorto coronaria.